Hallazgos:
Árbol traqueo-bronquial principal permeable. No se observa imágenes de condensación. Nódulo solido con broncograma aéreo, de 16 mm, en el segmento apicoposterior del lóbulo superior izquierdo, que retrae discretamente la pleura adyacente de leve mayor tamaño respecto a estudio previo (anteriormente medía 14 mm, imagen 78), con contenido líquido de aspecto necrótico y rodeado de otros pequeños nódulos satélite no mayores de 5 mm. Además se observa engrosamiento de los bronquiolos y tapones mucosos en relación al nódulo Opacidad nodular en vidrio esmerilado de 8 mm en el segmento basal anteromedial del lóbulo inferior izquierdo (imagen 246), sin cambios significativos. Imagen nodular de 5 mm en el segmento lateral del lóbulo inferior izquierdo, sin cambios (imagen 174) Superficies pleurales y pericardio sin alteraciones. Corazón de tamaño normal. Grandes vasos mediastínicos de trayecto y calibre normales. No se observa linfonodos mediastínicos mayores de 10 mm. Un linfonodo paratraqueal inferior izquierdo ha crecido de 6 a 7 mm y presenta intenso realce tras la administración de contraste. Esqueleto torácico sin lesiones traumáticas ni infiltrativas evidentes. IMRESION: Nódulo solido del lóbulo superior izquierdo, de leve mayor tamaño, por sus características, se plantea como primer diagnostico diferencial una TBC. Nódulo subsólido del lóbulo inferior izquierdo, sin cambios.